INFORME DE TC DE TÓRAX

DESCRIPCIÓN DE HALLAZGOS:
Arbol traqueobronquial principal permeable. Múltiples opacidades parcheadas en vidrio esmerilado, de predominio peribroncovascular y de lóbulos superiores en el eje axial y céfalo-caudal respectivamente. No se observan engrosamientos septales. Al comparar con radiografías previas hay franca regresión desde el día 4 de febrero. Bandas de aspecto cicatricial en el segmento superior del lóbulo inferior izquierdo No se observa derrame pleural ni neumotórax. La aorta ascendente mide 29 mm. El tronco de la arteria pulmonar mide 29 mm. Linfonodos mediastínicos de tamaño normal. Corazón de tamaño normal. No se observa derrame pericárdico. Hígado disminuido de densidad. Quiste óseo de 5 mm bien delimitado en cuerpo vertebral de T3.

IMPRESIÓN DIAGNÓSTICA:
Compromiso pulmonar multifocal en vidrio esmerilado, con regresión desde rx previas, compatible con edema en resolución. Esteatosis hepática.